INFORME DE TC DE TÓRAX
HALLAZGOS: Vía aérea traqueo-bronqueal principal permeable con algunas secreciones en traquea que se modifican post tos. Patrón en vidrio esmerilado y reticulo intralobulillar de distribución cortical y predominio basal y posterior, sin cambios significativos. Presenta algunas imágenes de bronquiolectasias por tracción lo que sugiere desarrollo de fibrosis. Nódulo en el segmento anterior de LSD (img. 78) poligonal que ha disminuido su tamaño respecto a examen anterior. Actualmente mide 12 mm. Nódulo en lobulo medio (img.85) de 4 mm y nódulo de 3 mm en segmento lingular (img.93) sin cambios sin cambios Bula subpleural en LSD sin cambios respecto a examen previo. Superficies pleurales y pericárdicas sin alteraciones. Corazón de tamaño normal. Grandes vasos mediastínicos de trayecto y calibre sin alteraciones. El tronco de la arteria pulmonar mide 26 mm. y la aorta ascendente mide 35 mm. Calcificaciones aisladas de pared en arco aortico. Los linfonofos hiliares y mediastínicos han disminuido de tamaño. Esqueleto torácico sin alteraciones destructivas. Reservorio de QMT en pared torácica izquierda.
IMPRESIÓN: Enfermedad pulmonar difusa, sin cambios significativos. Posiblemente NSIP fibrosa. Nódulos LSD indeterminados que han disminuido su tamaño Adenopatías hiliares y mediastínicas de menor tamaño